TC de tórax
Descripción de hallazgos: Acceso venoso central con reservorio para quimioterapia subclavio izquierdo, con su extremo distal en vena cava superior. Árbol traqueo bronquial principal de calibre normal y permeable. Nodulo de 22 nm en el lobulo superior derecho ( medía 1,7 cm). Nódulo de 5 mm en el segmento anterior del lobulo superior derecho (medía 3,7 mm). Nodulo de 8 mm en el segmento lateral del lobulo medio (medía 7 mm). Nodulo de 4,8 mm en el segmento superior del lobulo inferior izquierdo (medía 3,6 mm). Los restantes nodulos pulmonares no presentan cambios. No se observa la aparición de nuevos nódulos. No hay evidencias de derrame pleural ni neumotórax. Aorta torácica, arteria pulmonar y troncos arteriales supraaórticos de calibre normales y permeables. Pequeñas calcificaciones parietales a nivel del arco aórtico. Corazón de tamaño normal, sin derrame pericárdico. No se identifican adenopatías mediastínicas.
Impresión: Aumento de tamaño del nódulo medible del lobulo superior derecho y de algunos nodulos pulmonares subcentimétricos.